Informe de TC de tórax

Descripción de hallazgos:
Se obtiene adecuado contraste de la arteria pulmonar y sus ramas. El tronco de la arteria pulmonar mide 2.3 cm previo a su bifurcación. Se identifican defectos de llene de la arteria descendente derecha y sus ramas para el segmento superior del lóbulo inferior y segmentos basales. A izquierda no identifico defectos de llene. El árbol traqueo bronquial se encuentra permeable. La relación ventrículo derecho - ventrículo izquierdo es menor a 1. No se observan linfonodos mediastínicos mayores a 10 mm. Aorta de calibre normal.

Impresión:
Tromboembolismo pulmonar, sin signos de sobrecarga del ventrículo derecho.